HALLAZGOS:
Árbol traqueo-bronquial principal permeable, con algunas secreciones traqueales. No se observa imágenes sin imágenes de condensación ni nódulos sospechosos. No se observa derrame pleural. Pericardio sin alteraciones. Leve mayor grosor del tejido adiposo extra pleural derecho. Leve enfisema pulmonar centroacinar y paraseptal de predominio en lóbulos superiores. Corazón de tamaño normal. Grandes vasos mediastínicos de trayecto y calibre normales. Placas ateromatosas aórticas hipodensas parcialmente calcificadas, algunas de superficie irregular. Tronco supraaórticos permeables, con algunas placas ateromatosas. No se observan linfonodos mediastínicos ni hiliares aumentados de tamaño. No se identifican lesiones óseas infiltrativas ni destructivas evidentes en el esqueleto torácico. Cambios degenerativos en columna dorsal. Lesión de estirpe lipomatosa de aspecto no agresivo en el pilar diafragmático izquierdo de 15 x 15 x 25 mm.

IMPRESIÓN:
Control de cáncer renal derecho, sin signos de diseminación torácica. Enfisema pulmonar leve. Ateromatosis aórtica y de vasos supraaórticos.